INFORME DE TC DE TÓRAX
DESCRIPCIÓN DE HALLAZGOS: Árbol traqueo bronquial principal permeable. Compromiso pulmonar difuso caracterizado fundamentalmente por áreas de aumento de la densidad en vidrio esmerilado con opacidades reticulares sobrepuestas y engrosamiento septal, que probablemente reflejen edema pulmonar con componente intersticial y alveolar. Numerosas adenopatías mediastínicas prevasculares, paratraqueales superiores e inferiores y subcarinales, formando conglomerados que miden hasta 2 cm. Derrame pleural bilateral de moderada cuantía. Corazón aumentado de tamaño, marcapaso en pared torácica superior izquierda con electrodos a nivel de aurícula y ventrículos derechos. Calcificaciones e imágenes de Stent en arterias coronarias. No observo derrame pericárdico. No observo neumotórax.
IMPRESIÓN: Numerosas adenopatías mediastínicas. Alteración pulmonar difusa que resulta compatible tanto con edema pulmonar mixto, como distress respiratorio. Derrame pleural bilateral.